Tomografía computada de tórax
Hallazgos: Examen limitado por artefacto de movimiento. Se logra adecuado contraste a nivel de arteria pulmonar y ramas segmentarias. No se observan defectos de llene sugerentes de trombos. Arteria pulmonar a nivel de la bifurcación de calibre normal,mide 25 mm. Cámaras cardiacas de tamaño normal, sin desviación de septo y con relación VD/VI igual a 1. Árbol tráqueo-bronquial principal permeable. Engrosamiento difuso de paredes bronquilaes. Contenido espumoso en bronquio interlobar derecho. Grandes vasos mediastínicos de trayecto y calibre normal. Pulmones bien insuflados, sin imágenes de condensación. No se observa derrame pleural. No se observa linfonodos mediastínicos aumentados de tamaño. Nódulo tiroideos calcificados. Imágenes hipodensas en ambos senos renales compatibles con quistes parapielicos. Quiste renal izquierdo. Cambios degenerativos en columna dorsal
Impresión diagnóstica: Examen negativo para tromboembolismo pulmonar. Alteracion difusa de la via aerea. Nódulos tiroideos.